Hallazgos: Vía aérea principal permeable. Menor volumen del pulmón derecho, por signos de lobectomías media e inferior. No se observa focos de condensación, vidrio esmerilado ni nódulos pulmonares de carácter sospechoso. Grandes vasos mediastínicos de calibre normal, calcificaciones parietales aórticas y en el origen de los troncos supraaórticos. Aumento de tamaño tiroideo. Corazón de tamaño normal, no se observa derrame pericárdico. Adenopatía hiliar derecha de 15 mm en el eje menor. Engrosamiento pleural difuso derecho, con gruesas calcificaciones basales y posteriores. Sin lesiones óseas de carácter agresivo, cambios costales de toracotomía a derecha. Cálculos calcificados en el lumen vesicular. Atrofia renal derecha. Lesión nodular densamente calcificada de 40 mm hepática posteromedial derecha, compatible con quiste hidatídico calcificado.
Impresión diagnóstica: Cambios de aspecto secuelar postquirúrgico pleuropulmonares derechos. Ateromatosis aórtica. Adenopatía hiliar derecha. Bocio. Colelitiasis.